Hallazgos: Árbol tráqueo-bronquial principal permeable. Grandes vasos mediastínicos de trayecto y calibre normal. Nódulos pulmonares bilaterales, 3 en pulmón derecho y 2 en pulmón izquierdo, todos completamente calcificados, el mayor de ellos de 3 mm. Enfisema pulmonar bilateral de grado leve. No se observa derrame pleural. No se observa linfonodos mediastínicos aumentados de tamaño. Corazón aumentado de tamaño. Derrame pericárdico laminar. Calcificación de la válvula aórtica. Aorta ascendente dilatada, mide hasta 5.3 cm de diámetro a nivel de su tercio medio. Ateromatosis cálcica de aorta, ramas principales y arterias coronarias.
Impresión: Dilatación de aorta ascendente. Pequeños nódulos pulmonares calcificados. Ateromatosis cálcica aórtica y coronarias. Enfisema pulmonar leve.